Descripción de hallazgos: Tráquea y bronquios de calibre normal. Secuelas quirúrgicas en el pulmón derecho. Los nódulos pulmonares aleatorios bilaterales han aumentado significativamente de tamaño, a modo de ejemplo, un nódulo excavado del segmento anterior del lóbulo superior izquierdo aumentó de 9 a 12 mm y un nódulo basal posterior derecha adyacente a la cicatriz quirúrgica que medía 13 mm actualmente mide 21 mm. Menor compromiso alveolar derecho respecto del control previo, actualmente corresponde a leve vidrio esmerilado. Persisten bronquiectasias por tracción y cambios fibróticos asociados. Se ha resuelto el vidrio esmerilado periférico del pulmón izquierdo pero ha aparecido un área de vidrio esmerilado peribroncovascular en el lóbulo superior. No hay evidencia derrame pleural. Leve enfisema paraseptal, sin cambios. Corazón levemente aumentado de tamaño. Adelgazamiento miocárdico en septo interventricular, de aspecto secuelar isquémico. Calcificación en arterias coronarias y stents en ADA. No se observa derrame pericárdico. Cambios postquirúrgicos de cirugía de revascularización miocárdica con cerclajes esternales. Reservorio de quimioterapia con extremo distal de catéter en vena cava superior, con un trombo no oclusivo adosado a la pared de la vena cava superior No se han agregado adenopatías mediastínicas ni axilares. Arteria pulmonar de calibre normal. Aorta de calibre normal, elongada, con placas de ateroma calcificadas en las paredes. Vena cava superior y troncos vasculares supraaórticos de calibre normales. No se han agregado lesiones óseas destructivas. Secuelas de fracturas costales múltiples a derecha. Fractura por insuficiencia en cuerpo vertebral de L1.
Impresión: Incremento de tamaño de nódulos pulmonares bilaterales, de aspecto secundario. Menor compromiso alveolar pulmonar derecho y aparición de foco de vidrio esmerilado en el lóbulo superior izquierdo, pudiera ser de origen inflamatorio. Trombosis asociado a catéter en vena cava superior. Resto sin cambios significativos respecto del control previo del 18 de junio del 2018.